Tomografía computada de tórax

Hallazgos:
Árbol traqueo bronquial principal permeable. Pulmones bien insuflados, con algunos fenómenos atelectásicos bibasales. No se observan focos de condensación. No observo linfonodos mediastínicos aumentados de tamaño. Aorta ascendente aumentada de diámetro mide hasta 44 mm y disminuye de calibre en el origen de los vasos supraaórticos. La aorta se observa permeable, con algunas placas calcificadas en su pared, sin defectos endoluminales.. Tronco de la arteria pulmonar mide 27 mm y se observa permeable al igual que sus ramas. Corazón aumentado de tamaño. Relación VD-VI menor a 1. Engrosamiento del ventrículo izquierdo de hasta 18 mm, sin zonas de disminución de grosor. No se observa derrame pericárdico. No se observan adenopatías hiliares ni mediastínicas. Nódulo tiroideo derecho de 13 mm de diámetro.

Impresión diagnóstica:
Examen negativo para disección aórtica. Dilatación fusiforme de la aorta ascendente. Aumento de tamaño de cavidades ventriculares. Hipertrofia ventricular izquierda. Nódulo tiroideo derecho que se sugiere estudiar en forma dirigida